TC de tórax
Hallazgos: Árbol traqueobronquial principal permeable. Atelectasia segmentarias del lóbulo inferior derecho y subsegmentarias del lóbulo inferior izquierdo. No se identifican focos de condensación. Tampoco nódulos sospechosos. Derrame pleural bilateral leve, algo mayor a derecha donde también presenta un componente cisural. Grandes vasos de calibre y trayecto conservado. Arteria pulmonar mide 28 mm. Corazón de tamaño normal. No se identifica derrame pericárdico. Linfonodos mediastínicos de tamaño conservado. Esófago de calibre conservado. No se identifica aumento de volumen periesofágico. Esqueleto torácico visible sin alteraciones. En los cortes abdominales se observa leve ascitis.
Impresión: Atelectasias bibasales. Mínimo derrame pleural.